Tomografía computada de tórax

Descripción de hallazgos:
Árbol tráqueo-bronquial principal permeable. Grandes vasos mediastínicos de trayecto y calibre normal. Pulmones bien insuflados, sin imágenes de condensación ni nódulos. Granuloma calcificado en segmento lateral del lóbulo inferior derecho, benigno. Trazas de enfisema centrolobulillar. No se observa derrame pleural. Placa pleural calcificada en la superficie diafragmática, segmento basal anteromedial del lóbulo inferior izquierdo. No se observa linfonodos mediastínicos aumentados de tamaño. Corazón de tamaño normal. Esqueleto torácico sin alteraciones.

Impresión diagnóstica:
Placa pleural calcificada basal izquierda, inespecífica.